Hallazgos: Examen técnicamente adecuado, con buena opacificación de la arteria pulmonar y sus ramas. No se observan defectos de llene en el árbol arterial pulmonar compatibles con trombos. Tronco de la arteria pulmonar de 26 mm de diámetro. Cámaras cardiacas de tamaño conservado, con relación VD/VI < 1. Aorta de trayecto y calibre conservados, con placas ateromatosas, algunas de ellas calcificadas en el arco aórtico y aorta descendente, con dos pequeñas imágenes nodulares hipodensas en la pared de la aorta descendente de hasta 10 mm. Vasos supraaórticos sin alteraciones. No se observan linfonodos mediastínicos aumentados de tamaño. Superficies pleurales y pericardio sin alteraciones. Árbol traqueo-bronquial principal permeable. Se identifica bronquiectasias en el segmento basal posterior del lóbulo inferior derecho. No se observan imágenes de condensación ni nódulos sospechosos. Esqueleto torácico sin lesiones traumáticas agudas ni infiltrativas evidentes. Espondilosis dorsal. Irregularidad de la clavícula izquierda posiblemente secundario a fractura antigua. Imagen nodular mamaria izquierda de 10 mm. Aumento de volumen del lóbulo tiroideo izquierdo.
Impresión: Examen sin evidencias de tromboembolismo pulmonar. Bronquiectasias en el lóbulo inferior derecho. Ateromatosis aórtica con pequeñas lesiones nodulares en el la pared de la aorta descendente que impresiona corresponder a pequeños trombos. Nódulo mamario izquierdo. Bocio.